Tomografía computada de tórax
Descripción de hallazgos: Vía aérea principal permeable. No se observa focos de condensación. Pequeños nódulos pulmonares poligonales de hasta 4 mm (5), varios en relación a las cisuras. No se observa derrame pleural. Grandes vasos mediastínicos de calibre normal. Corazón de tamaño normal. Linfonodos mediastínicos de tamaño normal. Calcificaciones aórticas. Leve aumento de tamaño difuso de la glándula tiroides. Pequeñas hernias diafragmáticas posteriores con contenido adiposo. Calcificaciones puntiformes en el parénquima y nódulo suprarrenal a derecha de 16 mm, con densidad de - 36 UH. Placa y tornillos de osteosíntesis en clavícula derecha.
Impresión diagnóstica: Pequeños pulmonares bilaterales de naturaleza indeterminada. Nódulo suprarrenal derecho compatible con mielolipoma. Leve ateromatosis aórtica.